TC de tórax

Descripción de hallazgos:
Árbol traqueo-bronquial principal permeable. Pequeño bronquio traqueal para el segmento apical del lóbulo superior derecho. Pulmones sin imágenes de condensación ni nódulos sospechosos. Bronquiectasias quística aisladas en segmento superior del LID. Superficies pleurales y pericardio sin alteraciones. Corazón de tamaño normal. Grandes vasos mediastínicos de trayecto y calibre normales. No se observa linfonodos mediastínicos aumentados de tamaño. Pequeña hernia hiatal por deslizamiento. Cambios degenerativos en columna dorsal. Foco de enostosis en D11.

Impresión diagnóstica:
Examen sin evidencias de diseminación de su patología de base. Bronquiectasias focales en el lóbulo inferior derecho.